Hallazgos:
Árbol traqueobronquial permeable. Tubo endotraqueal ubicado a 20 mm de la carina. Escasas secreciones peri tubo. Moderado hidroneumotórax derecho. Derrame pleural moderado a izquierda, sin evidencia de tabicación. Atelectasias bibasales pasivas con escaso vidrio esmerilado adyacente. Nódulos calcificados bilaterales de hasta 3 mm, benignos. Mínimo neumomediastino. Grandes vasos mediastínicos de calibre y trayecto normales, permeables. Corazón de tamaño normal. Pericardio sin alteraciones. No se observan Linfonodos mediastínicos aumentados de tamaño. Moderado enfisema de partes blandas toráxico derecho. Sonda enteral con extremo distal en estómago. Catéter venoso central con extremo distal insinuado en vena cava superior. Tiroides heterogenea. Esqueleto toráxico sin evidencia de lesiones óseas traumáticas ni infiltrativas.

Impresión diagnóstica:
Hidroneumotorax moderado derecho. Derrame pleural moderado izquierdo. Atelectasias bibasales. Enfisema de partes blandas toráxico derecho.